TC de tórax
Hallazgos: Tráquea y bronquios principales permeables. Pulmones sin imágenes de condensación ni nódulos sospechosos. No se observa derrame pleural. No se observa linfonodos mediastínicos aumentados de tamaño. Corazón de tamaño conservado. Extensas calcificaciones en el plano de la válvula aórtica, su cuantificación de calcio es de 6165,5 UA. Calcificaciones en arterias coronarias. Aorta con placas calcificadas en su pared a nivel de la raíz, no se observa compromiso cálcico de la aorta ascendente. Pequeñas calcificaciones en el origen de la arteria subclavia izquierda. Esqueleto torácico sin lesiones traumáticas ni destructivas. Cambios degenerativos en columna dorsal.
Impresión: Signos de valvulopatía aórtica. Ateromatosis aortocoronaria.